Descripción de hallazgos: Examen técnicamente adecuado, con buena opacificación de la arteria pulmonar y sus ramas. No se observan defectos de llene en el árbol arterial pulmonar compatibles con trombos. Tronco de la arteria pulmonar de 22 mm de diámetro. Cámaras cardiacas de tamaño conservado, con relación VD/VI < 1. Grandes vasos mediastínicos sin alteraciones, algunas placas ateromatosas aórticas y de troncos supraaórticos. No se observan linfonodos mediastínicos aumentados de tamaño. Superficies pleurales y pericardio sin alteraciones. Árbol traqueo-bronquial principal permeable. Bandas atelectásicas bibasales, opacidad es de relleno alveolar basales derechas, que podría estar en contexto inflamatorio-infeccioso. Esqueleto torácico sin lesiones traumáticas ni infiltrativas evidentes.
Impresión: Examen sin evidencias de tromboembolismo pulmonar. Opacidades de relleno alveolar en el LID de probable contexto inflamatorio infeccioso. Atelectasias bibasales. Ateromatosis aórtica y de algunos troncos supraaórticos.